Tomografía computada de tórax

Descripción de hallazgos:
Arbol tráqueo bronquial principal permeable. Atelectasia subsegmentarias bibasales. No se observan imágenes de condensación. Nódulo sólido de 9 mm. ubicado en el segmento basal posterior del lóbulo inferior izquierdo (imagen 117). Superficies pleurales y pericardio sin alteraciones. Banda densa paracisural de 8 mm en el lóbulo medio Corazón de tamaño normal. Grandes vasos mediastínicos de trayecto y calibre normales. No se observan linfonodos mediastínicos aumentados de tamaño. Lesión lítica de aspecto agresivo en el arco posterior de la cuarta costilla derecha y en cuerpo vertebral de quinta vértebra torácica. Foco esclerótico de 7 mm en el arco de la cuarta costilla izquierda. Fractura en el arco anterior de la cuarta costilla derecha que impresiona en hueso patológico.

Impresión:
Nódulos pulmonares de naturaleza indeterminada, . Lesiones líticas de aspecto agresivo en cuarto arco costal derecho y quinta vértebra torácica. Fractura costal en hueso patológico de la cuarta costilla derecha.